INFORME DE TC DE TÓRAX
DESCRIPCIÓN DE HALLAZGOS: Árbol traqueo-bronquial principal permeable. No se observan imágenes de condensación. Pequeña opacidad nodular de 4 mm en segmento ápico posterior del lóbulo inferior izquierdo (imagen 102), sin cambios. Nódulo calcificado en segmento basal posterior del lóbulo inferior izquierdo, benigno. No han aparecido nuevos nódulos pulmonares. Atelectasia lineales basales izquierdas y en lóbulo medio. Superficies pleurales y pericardio sin alteraciones. Grandes vasos mediastínicos de trayecto y calibre normales. Corazón de tamaño normal. No se observan linfonodos mediastínicos aumentados de tamaño. Esqueleto torácico sin lesiones traumáticas ni infiltrativas evidentes.
IMPRESIÓN: Pequeño nódulo en el lóbulo inferior izquierdo de naturaleza indeterminada, sin cambios.